Tomografía computada de tórax
Descripción de hallazgos: Examen técnicamente adecuado, con buena opacificación de la arteria pulmonar y sus ramas. No se observan defectos de llene en el árbol arterial pulmonar compatibles con trombos. Tronco de la arteria pulmonar de 24 mm de diámetro. Cámaras cardiacas de tamaño conservado, con relación VD/VI < 1. Grandes vasos mediastínicos sin alteraciones. No se observan linfonodos mediastínicos aumentados de tamaño. Pericardio sin alteraciones. Mínimo derrame laminar bilateral asociado a atelectasias pasivas. Árbol traqueo-bronquial principal permeable. No se identifican imágenes de condensación ni nódulos pulmonares sospechosos mayores de 6 mm. Esqueleto torácico sin lesiones tinfiltrativas evidentes.
Impresión: Examen sin evidencias de tromboembolismo pulmonar. Mínimo derrame laminar bilateral.